Informe de TC de tórax
Hallazgos: Árbol tráqueo bronquial principal permeable. Se observan escasas secreciones adosadas a la pared de la tráquea supra esternal. Pulmones adecuadamente insuflados, sin imágenes de condensación ni nódulos. Aumento difuso leve de la densidad en vidrio esmerilado, con focos de mayor densidad ubicadas en el segmento superior del lóbulo inferior derecho, subpleurales, de carácter inespecífico que pudieran estar en contexto de foco infeccioso. Escaso derrame pleural bilateral, con atelectasias pasivas bibasales. Superficies pleurales y pericardio sin alteraciones. Corazón de tamaño normal. Grandes vasos mediastínicos de trayecto y calibre normales. El tronco de la arteria pulmonar mide 27 mm. No se observan linfonodos mayores a 10 mm en el mediastino. Esqueleto torácico sin lesiones destructivas. Sonda enteral con extremo distal en estómago. Esófago toracico dilatado. Edema difuso del tejido adiposo.
Impresión diagnóstica: Opacidad focal en vidrio esmerilado en el segmento superior en el lóbulo inferior derecho de carácter inespecífico, probablemente inflamatorio infeccioso. Mínimo derrame pleural bilateral, edema generalizado.